Hallazgos:
Árbol traqueo-bronquial principal permeable. Pulmones sin imágenes de condensación. Los nódulos pulmonares en control, ubicados en el LSD (imágenes 138 y 83) y en el segmento ápico posterior del LSI (imágenes 49 y 56), no muestran cambios significativas. Ya no se identifica el nódulo lingular que había aumentado de tamaño en el estudio previo. Opacidades reticulares y bronquiectasias por tracción basales bilaterales, más acentuadas a derecha, persisten sin variaciones. Superficies pleurales y pericardio sin alteraciones. Corazón de tamaño normal. Dilatación de la aorta ascendente hasta 41 mm, sin cambios. Resto de los vasos mediastínicos de trayecto y calibre normal. No se observa linfonodos mediastínicos aumentados de tamaño. Esqueleto torácico sin lesiones traumáticas ni infiltrativas evidentes. Nódulos tiroideos derechos hipodensos respecto parénquima tiroideo. Signos de esófago - entero anastomosis.

Impresión diagnóstica:
Resolución del nódulo lingular que había aumentado de tamaño en el estudio previo. Restantes nódulos pulmonares bilaterales sin cambios significativos. Leve dilatación de aorta ascendente, sin cambios. Nódulos tiroideos derechos.